TC de tórax

Descripción de hallazgos:
Arbol traqueobronquial principal permeable. Disminución de volumen de ambos campos pulmonares. Algunas áreas de enfisema pulmonar centrolobulillar, escasos quistes aéreos pulmonares bilaterales y bulas de hasta 23 mm. Opacidades reticulares periféricas, asociadas a extensas bronquiectasias y bronquielectasias por tracción, de predominio subpleural y hacia las bases pulmonares, particularmente de ambos lóbulos inferiores. Asocia extensa panalización de similar distribución, con compromiso predominante de las bases pulmonares. No se observan focos de condensación ni nódulos mayores a 6 mm. No se aprecia derrame pleural ni pericárdico. Corazón de tamaño normal. Grandes vasos mediastínicos de trayecto y calibre conservados. Leve ateromatosis cálcica aórtica. Algunas adenopatías mediastínicas paratraqueales inferiores derechas y paraaórticas de hasta 12 mm, que pueden estar en contexto de la enfermedad pulmonar difusa. Esqueleto torácico sin de lesiones infiltrativas evidentes. Cambios degenerativos de la columna dorsal.

Impresión:
Enfermedad pulmonar difusa con elementos de fibrosis, con patrón consistente con UIP. Enfisema pulmonar. Ateromatosis cálcica aórtica.